Descripción de hallazgos: Examen técnicamente satisfactorio. Se identifica trombo a nivel de la rama anterior del LSD la arteria pulmonar derecha y en ramas segmentarias basal posterior y lateral del LID. El tronco de la arteria pulmonar mide 36 mm en su diámetro transverso. Relación del VD/VI menor a 1. Aorta de calibre conservado, con calcificaciones parietales. Árbol tráqueo-bronquial principal permeable. Nódulo de 2 mm, de base pleural, en segmento anterior basal del LID. No se observa derrame pleural. No se observa linfonodos mediastínicos aumentados de tamaño. Corazón de tamaño normal, desplazado a izquierda por acentuado pectus excavatum.
Impresión: Tromboembolismo pulmonar segmentario, sin signos de sobrecarga del VD. Se da aviso a enfermera de sala. Dilatación del tronco de la arteria pulmonar. Nódulo en segmento anterior basal del LID de naturaleza indeterminada.